INFORME DE TC DE TÓRAX
HALLAZGOS: Tubo traqueal bien situado, a 22 mm de la carina. Árbol traqueo-bronquial principal permeable. Engrosamiento bronquial y bronquiolar, asociado bronquiectasias de predominio en ambos ápices, lóbulo medio y língula. Múltiples nódulos centrolobulillares, en patrón de árbol en brote mayor hacia la periferia, algunos de ellos confluentes, con áreas de vidrio esmerilado, y otros con pequeña cavitación central. Alguna atelectasia subsegmentarias bibasales y en relación al lóbulo superiores de aspecto cicatricial Pericardio sin alteraciones. Corazón de tamaño normal. Grandes vasos mediastínicos de trayecto y calibre normale, con algunas placas ateromatosas aórticas y de troncos supraaórticos. Múltiples adenopatías paratraqueales superiores e inferiores hiliares bilaterales y subcarinales. Miden hasta 12 mm de diámetro menor. Tiroides aumentada de tamaño de forma difusa. Lesión redondeada, de aspecto no agresivo en el cuerpo vertebral de T8. Se ha instalado un catéter yugular derecho cuyo extremo distal se ubica en vena cava superior.
IMPRESIÓN: Los hallazgos descritos pueden estar en contexto de un cuadro inflamatorio-infeccioso, como primera posibilidad a considerar una reactivación de TBC Lesión redondeada, de aspecto no agresivo en el cuerpo vertebral de T8, puede corresponder a un hemangioma. Tiroides aumentada difusamente de tamaño, libre complementar con ecografía tiroides en forma diferida.